Hallazgos: Árbol traqueo-bronquial principal permeable. No se observan focos de condensación ni nódulos sospechosos. Superficies pleurales y pericardio sin alteraciones. Corazón de tamaño conservado. Grandes vasos mediastínicos de trayecto y calibre conservado. Linfonodos mediastínicos de tamaño conservado. No se observan lesiones óseas traumáticas ni destructivas. Reservorio de catéter en hemitórax superior izquierdo con extremo en vena cava superior.
Impresión: Estudio sin evidencia de diseminación de primario conocido.